Informe de TC de tórax
Descripción de hallazgos: Leve engrosamiento bronquial bilateral. Se ha desarrollado una atelectasia del segmento anterior del LSD, con ocupación de estos bronquios por secreciones. Persisten los nódulos y opacidades nodulares bilaterales de predominio basal posterior, sin cambios. No se observan focos de condensación Tenue patrón de atenuación en mosaico de predominio en lóbulos superiores, similar a estudio previo. No se observa neumotórax ni derrame pleural. Corazón de tamaño normal. Grandes vasos mediastínicos de trayecto y calibre conservado. No se observan linfonodos mediastínicos mayores de 10 mm. El nódulo tiroideo es menos evidente en este estudio. Esqueleto torácico sin lesiones traumáticas ni infiltrativas evidentes.
Impresión: Cambio inflamatorios bronquiales. Patrón de atenuación en mosaico compatible con cambios obstructivos de la vía aérea distal, sin cambios al comparar con el examen anterior. Atelectasia del segmento anterior del lóbulo superior derecho. Nódulos pulmonares bilaterales de naturaleza indeterminada, sin variaciones.